Tomografía computada de tórax
Hallazgos: Árbol traqueo-bronquial principal permeable. Múltiples focos en vidrio esmerilado de distribución periférica y peri bronco vascular, algunos de ellos de morfología redondeada, que comprometen todos los lóbulos pulmonares. Finas opacidades en banda subpleurales en ambos lóbulos inferiores. No se observan focos de condensación. Superficies pleurales y pericardio sin alteraciones. Corazón de tamaño normal. Grandes vasos mediastínicos de trayecto y calibre normales. No se observan linfonodos mediastínicos aumentados de tamaño. Esqueleto torácico sin lesiones de aspecto agresivo.
Impresión: Hallazgos altamente sugerentes de neumonía por COVID 19.